TC de tórax
Hallazgos: Tráquea y bronquios principales permeables. Artefacto de movimiento de predominio basal que limita la evaluación del examen, bajo estas condiciones no se identifica imagen de condensación ni nódulos. Atelectasias subsegmentarias bilaterales de predominio basal. Corazón de tamaño normal. Pericardio sin alteraciones. No se observa derrame pleural ni neumotórax. Grandes vasos mediastínicos de trayecto y calibre normal. No se observan linfonodos mediastínicos aumentado de tamaño. Esqueleto torácico sin lesiones evidentes.
Impresión diagnóstica: Examen sin hallazgos significativos.